Hallazgos: Arbol traqueobronquial principal permeable, de calibre normal. Fenómenos hipoventilatorios periféricos en el aspecto posterior de ambos lóbulos inferiores. No se observa imágenes de condensación, masas ni nódulos. No se observa derrame pleural ni neumotórax. Grandes vasos del mediastino de calibre normal y permeables. Corazón de tamaño normal, sin derrame pericárdico. No se observan adenopatías axilares, hiliares ni mediastínicas.
Impresión: Examen sin hallazgos patológicos significativos.